Tomografía computada de tórax
Hallazgos: Árbol traqueo-bronquial principal permeable. No se observa imágenes de condensación. Nódulo sólido de 2 mm en segmento superior de la língula (imagen 126) y otro nódulo sólido de 4 mm en el segmento basal lateral del lóbulo inferior izquierdo (imágen 195). Pequeños nódulos calcificados bilaterales de hasta 2 mm, benignos. No se observa derrame pleural ni neumotórax. Superficie pleural y pericardio sin alteraciones. Vasos mediastínicos de calibre y trayecto normal. Corazón de tamaño normal. No se observan linfonodos mediastínicos ni hiliares aumentados de tamaño. No se observan lesiones óseas infiltrativas.
Impresión: Pequeños nódulos pulmonares izquierdos, de naturaleza indeterminada.